INFORME DE TC DE TÓRAX

DESCRIPCIÓN DE HALLAZGOS:
Arbol tráqueo bronquial principal permeable. Pulmones bien insuflados, sin imágenes de condensación ni nódulos pulmonares. No se observa linfonodos mediastínicos mayores de 10 mm. La aorta ascendente mide 28 y el tronco de la arteria pulmonar mide 33 mm. Catéter y reservorio de quimioterapia en relación al músculo pectoral mayor izquierdo, con extremo distal en vena cava superior. Esqueleto torácico sin alteraciones.

IMPRESIÓN:
Sin hallazgos sugerentes de diseminación secundaria en el tórax. Leve dilatación del tronco de la arteria pulmonar.